TC de tórax

Hallazgos:
Se logra adecuado contraste a nivel de arteria pulmonar y ramas segmentarias. No se observan defectos de llene sugerentes de trombos. Arteria pulmonar a nivel de la bifurcación de calibre normal-alto, mide 30 mm de diámetro. Cámaras cardiacas de tamaño normal, sin desviación de septo y con relación VD/VI menor a 1. Leve derrame pericárdico. Árbol tráqueo-bronquial principal permeable. Grandes vasos mediastínicos de trayecto y calibre normal. Pulmones bien insuflados, sin imágenes de condensación. Engrosamiento del intersticio axial, asociado a algunas áreas parcheadas de vidrio esmerilado. Moderado derrame pleural bilateral.Algunas calcificaciones en planos pleurales basales, inespecíficas. No se observa linfonodos mediastínicos aumentados de tamaño. Gran hernia hiatal por deslizamiento. Fracturas por flexocompresión de T11 y L1, sin aparente retropulsión de segmento posterior.

Impresión:
Examen sin evidencias para tromboembolismo pulmonar. Los hallazgos descritos a nivel pulmonar pueden estar en el contexto de edema intersticial. Moderado derrame pleural. Leve derrame pericárdico. Hernia hiatal por deslizamiento. Fracturas por compresión de T11 y L1